Tomografía computada de tórax
Hallazgos: Adecuado contraste de la arteria pulmonar y sus ramas, no se observaron defectos de llenado que sugieran trombos. Tronco de la arteria pulmonar de calibre normal. Corazón de de tamaño normal, no se observa derrame pericárdico. No ha aparecido derrame pleural. Sonda enteral avanzada a abdomen. Aumento de tamaño de las atelectasias de las regiones posteriores de ambos pulmones, especialmente en los lóbulos inferiores. No se observaron adenopatías. Vía aérea principal permeable, secreciones en el lumen de la tráquea. Se instaló tubo traqueal con extremo distal a 34 mm de la carina. Resto del examen sin nuevos hallazgos que consignar.
Impresión: Sin evidencias de tromboembolismo pulmonar. Aumento de tamaño de las atelectasias bilaterales.